TC de tórax

Descripción de hallazgos:
Árbol traqueo bronquial principal permeable. No se observan imágenes de condensación. Engrosamiento del intersticio intralobulillar con un patrón reticular asociado a bronquioloectasias por tracción predominantemente cortical y de lóbulos inferiores, sin un claro gradiente ápico basal. No se identifican áreas de panalización. Aumento de la densidad en vidrio esmerilado que podría corresponder a hipoventilacion o edema Imagen de aspecto quístico aislada en segmento anterior del LSD de 6 mm. Superficies pleurales y pericardio sin alteraciones. Corazón de tamaño normal. Ateromatosis de arterias coronarias. Grandes vasos mediastínicos de calibre y trayecto conservados. Calcificaciones parietales aórticas. Catéter venoso central derecho con extremo distal en vena cava superior. Linfonodos mediastínicos aumentados discretamente de tamaño predominantemente paratraqueal derecho, aortopulmonar, prevascular, y periesofágicos, de hasta 9 mm. Sonda enteral con extremo inferior avanzado hacia el abdomen. Tiroides discretamente aumentada de tamaño. Esqueleto torácico sin lesiones óseas traumáticas ni destructivas.

Impresión:
Signos de enfermedad pulmonar intersticial difusa fibrosante, con patrón de posible UIP. Ateromatosis aortocoronaria. Bocio tiroideo.